INFORME DE TC DE TÓRAX
HALLAZGOS: Tráquea y bronquios principales permeables. Parénquima pulmonares de volumen y arquitectura conservada. En ambos campos persisten nódulos pulmonares de predominio sub-sólido, los que no han variado significativamente ni se han agregado nuevos nódulos. Banda atelectásica en el lóbulo inferior derecho, sin variación. Corazón y vasos mediastínicos de calibre y trayecto normales. No hay derrame pleural ni pericárdico. No observo adenopatías mediastínicas. No se demostró lesiones óseas sospechosas.
IMPRESIÓN: Pequeños nódulos pulmonares sub-sólidos de aspecto indeterminado que han permanecido estables.